Informe de TC de tórax
Hallazgos: Árbol traqueo-bronquial principal permeable, con engrosamiento de paredes bronquiales. Leve disminución de los volúmenes pulmonares, con áreas de panalización periférica que presentan gradiente ápico basal, asociado a retículo intralobulillar y bronquiectasias - bronquielectasias por tracción, que impresionan estables respecto a estudio previo. Áreas de vidrio esmerilado en el lóbulo superior y medio del pulmón derecho. No se observa derrame pleural ni pericárdico. Corazón de tamaño levemente aumentado. Grandes vasos mediastínicos de trayecto y calibre normales. Escasas placas ateromatosas calcificadas en el arco aórtico. No se observan linfonodos mediastínicos aumentados de tamaño. Tórax por insuficiencia de los cuerpos vertebrales de T6 y T12, sin cambios. Espondilosis multisegmentaria.
Impresión: Enfermedad pulmonar intersticial difusa con patrón UIP. Áreas de vidrio esmerilado en el pulmón derecho que puede estar en contexto de proceso inflamatorio - Infeccioso.